TC de tórax
Descripción de hallazgos: Vía aérea principal permeable. Pulmones sin imágenes de condensación. Disminución de tamaño y densidad de la opacidad pulmonar del segmento medial del lóbulo medio. Estabilidad en el tamaño y forma de las demás opacidades nodulares peribronquiolares del segmento anterior del lóbulo superior derecho, la mayor de 8 mm. No han aparecido otros nódulos pulmonares. No se observa derrame pleural. Corazón con leve dilatación de cámaras derechas, sin derrame pericárdico. Calcificaciones coronarias. Grandes vasos mediastínicos permeables y de calibre normal. Placas de ateroma parietales aórticas, algunas calcificadas. No se observan adenopatías mediastínicas, hiliares ni axilares. Reservorio de quimioterapia en región pectoral derecha, con extremo del catéter en vena cava superior. No se identifican lesiones óseas traumáticas ni infiltrativas. Tiroides aumentada de tamaño con un nódulo hipodenso a izquierda, sin cambios.
Impresión diagnóstica: Disminución de tamaño de la opacidad del lóbulo medio y estabilidad de los demás nódulos derechos. Ateromatosis aorto-coronaria. Bocio nodular. Leve dilatación de cámaras cardíacas derechas.